Tomografía computada de tórax

Hallazgos:
Árbol traqueo-bronquial principal permeable. Moderado enfisema centrolobulillar y paraseptal. Nódulo sólido de 8 mm en el segmento basal lateral del LID (im 98). Otros pequeños nódulos derechos de hasta 4 mm. Superficies pleurales y pericardio sin alteraciones. Corazón de tamaño normal. Calcificaciones coronarias. Aorta y arteria pulmonar de calibre normal. Calcificaciones parietales aórticas. No se observa adenopatías mediastínicas ni hiliares. Esqueleto torácico sin lesiones traumáticas ni infiltrativas evidentes. Dilatación de la aorta infrarrenal parcialmente visible, con calcificaciones en la pared de la aorta.

Impresión diagnóstica:
Enfisema pulmonar. Nódulo pulmonar derecho, de origen indeterminado. Dilatación aneurismática de la aorta infrarrenal.